Tomografía computada de tórax
Hallazgos: Tráquea y bronquios permeables y de calibre conservado. Pequeño nódulo pulmonar de 2 mm. en el segmento apical del lóbulo superior derecho. Pequeño nódulo de 3 mm. en el segmento lateral del lóbulo medio. Opacidad hipo-ventilatorias basales posteriores bilaterales. Grandes vasos de trayecto y calibre conserva. La aorta ascendente mide 30 mm. y la descendente 21 mm. El tronco de la arteria pulmonar principal mide 23 mm. Leve pectum excavatum con índice de Haller de 2.9. Adenopatías mediastínicas paratraqueales, pre-vasculares en la ventana aorto-pulmonar e hiliares bilaterales, la mayor de ellas de la ventana aorto-pulmonar de 3.4 cm. Adenopatías cervicales, de mayor tamaño a izquierda.
Impresión: Adenopatías mediastínicas compatibles con síndrome linfoproliferativo. Pequeños nódulos pulmonares derechos de naturaleza indeterminada. Pectum excavatum.